TC de tórax
Hallazgos: Extensa masa sólida del lóbulo superior derecho, con realce heterogéneo, que invade el mediastino hasta el nivel subcarinal, infiltrando las venas braquiocefálicas y la vena cava superior, engloba el arco aórtico y los troncos supraaórticos, así como en el tercio inferior de la tráquea y el bronquio fuente derecho, también infiltra todas las estructuras broncovasculares para el lóbulo superior derecho. En algunas áreas de la masa hay pérdida del plano adiposo extrapleural. Enfisema centrolobulillar confluente y paraseptal sustancial, predominantemente en lóbulos superiores, con grandes bulas apicales, especialmente a izquierda. Dos nódulos sólidos de los segmentos basales posteriores de los lóbulos inferiores, de 5 mm a derecha y 7 mm de izquierda (imágenes 257 y 221, respectivamente). Líquido pleural laminar adyacente a la masa antes descrita. Corazón de tamaño normal. No se observa derrame pericárdico. Trombosis central de las venas yugulares internas, de la vena subclavia derecha y de la vena cava superior, marcada circulación colateral del hemitórax izquierdo y superior, el contraste llega a la aurícula derecha a través de la vena cava inferior por el sistema ácigos y venas de la pared toracoabdominal Aorta y tronco de la arteria pulmonar de calibre normal. Placas de ateroma hipodensas de la aorta. Leve dilatación de arterias bronquiales. Adenopatías cervicales inferiores bilaterales, retropectorales y axilares derechas y supraclaviculares de hasta 31 mm. Esqueleto torácico sin lesiones traumáticas ni destructivas. Múltiples lesiones hepáticas hipodensas.
Impresión: Masa pulmonar de aspecto neoplásico con invasión del mediastino, según lo descrito. Trombosis aguda de las venas yugulares internas, subclavia derecha y vena cava superior. Adenopatías cervicales inferiores, supraclaviculares y axilares. Nódulos pulmonares de los lóbulos inferiores, inespecíficos. Enfisema pulmonar avanzado buloso. Lesiones focales hepáticas sugerentes de implantes secundarios.